Tomografía computada de tórax
Descripción de hallazgos: Vía aérea central permeable, tubo traqueal a 20 mm de la carina. Leve derrame pleural bilateral. Condensación - atelectasia de gran parte de los lóbulos inferiores. Focos de condensación parcheados en los segmentos posteriores de los lóbulos superiores. Nódulo sólido de 4 mm en el segmento medial del lóbulo medio. Tiroides aumentada de tamaño, con varios nódulos bilaterales. Dilatación de la arteria pulmonar hasta 33 mm. Calcificaciones aórticas. Corazón de tamaño conservado, calcificaciones en el anillo mitral, no se observa derrame pericárdico. Adenopatías de hasta 14 mm paratraqueales inferiores bilaterales. Sonda enteral avanzada a estómago. Calcificación en el seno renal izquierdo de 7 mm, parcialmente visualizada. Catéter yugular derecho con extremo distal en vena braquiocefálica derecha.
Impresión: Focos de condensación bilaterales, compatibles con neumonía. Condensación - atelectasia de los lóbulos inferiores. Leve derrame pleural bilateral. Bocio nodular. Dilatación de la arteria pulmonar. Adenopatías mediastínicas. Ateromatosis aórtica. Nefrolitiasis izquierda.